TC de tórax
Hallazgos: Árbol traqueo - bronquial principal permeable. Nódulos de 3 mm en segmento apical del lóbulo superior derecho (imagen 57), de 4 mm en segmento apicoposterior de lóbulo superior izquierdo (imagen 52) y de 4 mm en segmento basal lateral del lóbulo inferior izquierdo (imagen 192) método sin variaciones. No han aparecido otros nódulos. Superficies pleurales y pericardio sin alteraciones. Corazón de tamaño normal. Grandes vasos mediastínicos de trayecto y calibre normal. Ateromatosis cálcica de la aorta. Reservorio de quimioterapia en la región pectoral izquierda con extremo distal en vena cava superior. No se observa linfonodos mediastínicos aumentados de tamaño. Esqueleto torácico sin lesiones traumáticas ni destructivas. Nódulo tiroideo izquierdo heterogéneo de 16 mm, sin cambios.
Impresión: Nódulos pulmonares bilaterales, estables en dos años. Nódulo tiroideo izquierdo.